TC DE TÓRAX

HALLAZGOS:
Árbol tráqueo-bronquial principal permeable. Bronquiectasias por tracción a nivel del pulmón izquierdo, lóbulo medio e inferior derecho. Se observan imágenes en vidrio esmerilado difuso comprometiendo globalmente el lobulo inferior izquierdo y parte de superior, asociado a patrón reticular. Atelectasia pasiva en el parénquima de lóbulo inferior derecho, adyacente al derrame, adquiriendo ésta una configuración nodular hacia su extremo superior a nivel del bronquio del segmento superior, de aproximadamente 19mm, ya presente en examen previo, por lo que se sugiere estudiar u obtener correlación histológica. Focos de condensación en ambos pulmones. Derrame pleural bilateral, moderado a derecha, el cual se encuentra encapsulado. Extensa placa calcificada de la pleura hemitórax izquierdo a nivel de su mitad inferior. Se observa linfonodo pretraqueal de 12 mm de diámetro. Grandes vasos mediastínicos de trayecto y calibre normal. Leve dilatación de aorta ascendente y descendente. Calcificaciones parietales de la aorta y ambas carótidas comunes. Corazón aumentado de tamaño. Se observa aneurisma calcificado en la base del ventrículo izquierdo. Marcapaso con resincronizador con electrodos en aurícula derecha, ventrículo derecho y seno coronario. Espondilosis dorsal.

IMPRESIÓN:
En ausencia de un cuadro de infección, los hallazgos descritos son compatibles con toxicidad a drogas, aún cuando llama la atención lo precoz de la aparición de estas manifestaciones (10 días). Atelectasia pasiva de lóbulo medio e inferior derecho, con imagen nodular que se sugiere estudiar.